Descripción de hallazgos: Examen técnicamente adecuado, con buena opacificación de la arteria pulmonar y sus ramas. No se observan defectos de llene en el árbol arterial pulmonar compatibles con trombos. Tronco de la arteria pulmonar de 31 mm de diámetro, sin cambios. Cardiomegalia global con relación VD/VI < 1. Ateromatosis coronaria. No hay derrame pericárdico. Resto de grandes vasos mediastínicos sin alteraciones. Ateromatosis aórtica y de vasos supraaórticos. No se observan linfonodos mediastínicos mayores de 10 mm. Moderado derrame pleural bilateral, mayor a derecha, de mayor cuantía que en estudio de agosto de este año, asociado a atelectasias pasivas bibasales. Árbol traqueo-bronquial principal permeable. Pulmones poco insuflados, sin imágenes de condensación. Opacidades en vidrio esmerilado difusas bilaterales, de similar extensión y distribución que en estudio previo. Se asocian a leve engrosamiento septal liso, sin cambios. Esqueleto torácico sin lesiones de aspecto agresivo. Fracturas costales derechas conocidas. Persiste cuerpo hiperdenso en partes blandas de la pared anterior del hemitórax derecho. En los segmentos visibles del abdomen se aprecia aparición de escasa cantidad de líquido perihepático, signos de daño hepático crónico y esplenomegalia.
Impresión: Examen sin evidencias de tromboembolismo pulmonar. Moderado derrame pleural bilateral, mayor a derecha, de mayor cuantía que en estudio previo y con mayor componente atelectásico pasivo bibasal. Signos de edema pulmonar, sin cambios. Aparición de leve cantidad de líquido libre perihepático. Resto del estudio sin cambios significativos.